Informe de TC de tórax

Hallazgos:
Aterosclerosis aórtica principalmente en el cayado, y aorta descendente. Aorta ascendente en el de calibre conservado, mide 39 mm en la región tubular. La región sinusal mide 38 mm y el anillo valvular 23 mm. Dilatación de la aorta descendente proximal con un diámetro máximo de 28 mm. Densidad instalado una endoprótesis de la aorta descendente en el tercio medio hacia distal que cubre la región aneurismática de la aorta abdominal. El lumen se observa permeable y de calibre normal. Endofuga de medio de contraste en la región inferior de la prótesis y que se extiende hacia proximal por la región posterior de esta a la altura del aneurisma visible en estudio pre-operatorio. La laguna vascular mide 30 mm de diámetro. El lumen excluido de la prótesis en la región abdominal presenta un hematoma organizado. Troncos supraaórticos permeables y calibre conservado. Arteria pulmonar de calibre normal. Aterosclerosis coronaria. Corazón de tamaño normal. No se observa engrosamiento ni derrame pericárdico. Árbol traqueo-bronquial principal permeable. Atelectasias subsegmentarias bibasales. No se observan focos de condensación ni nódulos mayores de 5 mm. No se observa engrosamiento ni derrame pleural. Esqueleto torácico sin evidencia de lesión ósea traumática ni destructiva. Osificación de ligamento longitudinal anterior en segmentos dorsales.

Impresión diagnóstica:
Aterosclerosis aórtica. Leve dilatación de aorta descendente proximal. Endoprótesis toracoabdominal permeable. Signos endoleak tipo I en la región distal de la prótesis.